TC de tórax

Antecedentes clínicos:
Neoplasia de páncreas. Etapificación.

Descripción de hallazgos:
Tráquea y bronquios permeables. Leve engrosamiento bronquial bilateral. Incontables nódulos pulmonares de distintos tamaños en ambos pulmones, algunos ovalados bien definidos y otro de morfología irregular. A derecha el mayor de ellos mide 14,4 mm (imagen 213) y izquierda 16,5 mm (imagen 213). No se observa derrame pleural. Leve engrosamiento septal basal izquierdo. Superficies pleurales normales, sin derrame. Aorta torácica y arteria pulmonar de calibre conservado. Corazón de tamaño normal. Adenopatías mediastínicas e hiliares bilaterales, las hiliares de mayor tamaño de hasta 16 mm. Adenopatía retrocrural lateralizada a derecha de 21 mm. No se observan lesiones óseas destructivas o infiltrativas. Linfonodos cervicales inferiores y axilares normales.

Impresión:
Nódulos pulmonares bilaterales compatibles con metástasis. Adenopatías hiliares y mediastínicas. Adenopatía retrocrural.